INFORME DE TC DE TÓRAX
DESCRIPCIÓN DE HALLAZGOS: Arbol tráqueo bronquial principal permeable. Pulmones hipoinsuflados. Cicatriz parenquimatosa apical derecha, asociado a dilatación bronquial. No se observan focos de condensación. Escasas imágenes de enfisema. Atelectasias basales posteriores de derecha. Derrame pleural derecho marginal. Corazón de tamaño normal. No se observa derrame pericárdico. Placas ateromatosas aórticas y de tronco supraaórticos. Aterosclerosis coronaria. No se observan adenopatías hiliares o mediastínicas. Pequeña hernia hiatal. Espondilosis dorsal leve.
IMPRESIÓN DIAGNÓSTICA: Examen sin hallazgos sugerentes de compromiso infeccioso del tórax. Leve derrame pleural derecho. Aterosclerosis aórtica y coronaria.